Tomografía computada de tórax
Hallazgos: Tráquea y bronquios principales permeables. No se identifican imágenes de condensación ni nódulos pulmonares de aspecto sospechoso. Nódulo calcificado de 4 mm en lóbulo superior derecho, benigno. Arteria subclavia derecha aberrante como variante anatómica. Restantes grandes vasos mediastínicos de calibre y trayecto conservados. Algunas placas ateromatosas hipodensas en el arco aórtico y aorta descendente. Corazón de tamaño normal. Superficies pleurales y pericardio sin alteraciones. No se identifican adenopatías mediastínicas ni hiliares. Esqueleto torácico sin lesiones infiltrativas evidentes. Diminución de altura de un cuerpo vertebral cervical.
Impresión diagnóstica: Estudio sin evidencia diseminación torácica de primario conocido. Leve ateromatosis aórtica.